Informe de TC de tórax
Hallazgos: Árbol traqueo-bronquial principal permeable. No se observa focos de condensación ni nódulos pulmonares de carácter sospechoso. Pequeño nódulo de 2 mm en el segmento anterior del lóbulo superior derecho (imagen 86). Atelectasia subsegmentaria en la língula. Superficies pleurales y pericárdica sin alteraciones. Corazón de tamaño normal. Grandes vasos mediastínicos de calibre y trayecto normales. No se observa linfonodos mediastínicos aumentados de tamaño. Esqueleto torácico sin lesiones traumáticas ni destructivas evidentes. Disminución difusa de la densidad hepática. Foco de adelgazamiento cortical renal derecho, de aspecto cicatricial.
Impresión: Pequeño nódulo pulmonar derecho, inespecífico. Esteatosis hepática difusa.